Tomografía computada de tórax
Antecedentes: Obs tromboembolismo pulmonar.
Hallazgos: Defectos de llene compatibles con trombos en el segmento apical del lóbulo superior derecho. El tronco de la arteria pulmonar de calibre conservado. Corazón de tamaño normal. La relación VD - VI menor de 1. No se observan trombos intracavitarios. Aorta torácica trayecto y calibre normal. Tráquea y bronquios permeables. Opacidades atelectásicas bibasales. No se observan focos de condensación ni nódulos mayores de 3 mm. Superficies pleurales normales. Estructura ósea sin lesiones.
Impresión diagnóstica: Hallazgos compatibles con tromboembolismo pulmonar segmentario sin signos de sobrecarga derecha.